Informe de TC de tórax
Hallazgos: Vía aérea principal permeable. No se observa focos de condensación. Atelectasias subsegmentarias en el lóbulo inferior derecho. No se observa nódulos mayores de 5 mm. Leve enfisema centro lobulillar bilateral. Grandes vasos mediastínicos de calibre conservado. Corazón de tamaño normal. Linfonodos mediastínicos de tamaño normal. Pequeña imagen radiolúcida de bordes escleróticos en el séptimo arco costal izquierdo, de aspecto no agresivo.
Impresión: Enfisema pulmonar leve.